Tomografía computada de tórax
Hallazgos: Vía aérea principal permeable, con algunas secreciones en la tráquea. Atelectasia parcial del lóbulo medio. Bandas parenquimatosas retractiles en las regiones anteromediales de los lóbulos superiores, mayor a izquierda. No se identifica nódulos pulmonares sospechosos ni derrame pleural. Grandes vasos mediastínicos permeables y de calibre normal. Corazón de tamaño normal, sin derrame pericárdico. Pequeña hernia hiatal por deslizamiento. No se observa adenopatías mediastínicas ni hiliares. No se identifica nódulos ni colecciones mediastínicas, sólo engrosamiento laminar en el mediastino anterior. Nódulo tiroideo derecho, heterogéneo de 27 mm. Esqueleto torácico sin lesiones infiltrativas. Secuelas de fracturas costales izquierdas.
Impresión diagnóstica: Sin evidencia de diseminación secundaria. Cambios de aspecto post actínico pulmonares en lóbulos superiores y en mediastino anterior. Atelectasia del lóbulo medio. Nódulo tiroideo derecho. Pequeña hernia hiatal.